Informe de TC de tórax

Hallazgos:
Insuflación pulmonar adecuada. Pequeña densidad triangular de aproximadamente 3 mm. en el segmento anterior del lóbulo superior derecho en situación paracardíaca. Nódulo de 2 mm. de diámetro en el segmento basal lateral del lóbulo inferior izquierdo. Bula de 2,6 cm en el segmento basal anterior del lobulo inferior derecho. Bula de 1 cm de diámetro en el segmento basal posterior del lobulo inferior izquierdo, El árbol tráqueo bronquial principal se observa permeable. Calcificaciones parietales aórticas. No se observa linfonodos mediastínicos aumentados de tamaño. Cámaras cardíacas de tamaño normal. No se observa derrame pericárdico.

Impresión diagnóstica:
Pequeño nódulo triangular de aspecto benigno en el segmento anterior del lóbulo superior derecho. Pequeño nódulo de naturaleza indeterminada en el lóbulo inferior izquierdo.